TC DE TÓRAX

HALLAZGOS:
Tronco y ramas de arteria pulmonar permeables. Respecto a las ramas intrapulmonares éstas se observan permeables, sin evidenciar tromboembolismo actual. Corazón de tamaño conservado sin dilatación ni hipertrofia de VD. Aorta torácica no opacificada en este estudio, presenta ateroma cálcico leve del arco. No hay adenopatías mediastínicas. Tráquea y grandes bronquios permeables, de calibre normal. Parénquima pulmonar bien insuflado, cicatriz parenquimatosa lineal en el lóbulo inferior izquierdo. Pequeñas imágenes de impactación mucosa bronquial.

IMPRESIÓN:
Sin evidencia de tromboembolismo pulmonar actual. Ateromatosis cálcica aórtica.